TC de tórax
Descripción de hallazgos: Vía aérea principal permeable. No se observa focos de condensación. Pequeño nódulo pulmonar de 3 mm en el segmento apicoposterior del lóbulo superior izquierdo (imagen 79). No se observa derrame pleural. Grandes vasos mediastínicos de calibre normal, permeables. Corazón de tamaño normal. No se observa derrame pericárdico. Linfonodos mediastínicos de tamaño normal. Esqueleto torácico sin lesiones destructivas.
Impresión: Pequeño nódulo pulmonar del lóbulo superior izquierdo de naturaleza indeterminada.